Informe de TC de tórax
Hallazgos: Árbol tráqueo-bronquial principal permeable. Grandes vasos mediastínicos de trayecto y calibre normal. Pulmones bien insuflados, sin evidencias de condensación. Secuelas de neumonitis actínica en el lóbulo superior derecho, sin variación. Evolución comparativa de nódulos pulmonares: Ubicación 23.11.2010 (mm.) 19.01.2012 (mm.) Segmento posterior, del LSD 2 3 segmento lateral (cisura), LM 2 2 segmento lateral, del LM 3 3 segmento medial, del LM 4 4 segmento basal posterior, LID 4 4 segmento basal posterior, del LII 6 6,5 segmento apical, del LSD 5,5 5,5 No se han agregado nuevos nódulos pulmonares a los ya descritos. Bandas atelectasicas bibasales. No se observa derrame pleural. No se observa linfonodos mediastínicos aumentados de tamaño. Corazón de tamaño normal.
Impresión diagnóstica: Pequeños nódulos pulmonares bilaterales, de naturaleza indeterminada, sin variación en comparación a examen previo. Secuelas de neumonitis actínica en el lóbulo superior derecho.